TC DE TÓRAX
HALLAZGOS: Árbol tráqueo-bronquial principal permeable. Grandes vasos mediastínicos de trayecto y calibre normal. Calcificaciones parietales aórticas. Pulmones bien insuflados, sin sombras de condensación. Nódulo subpleural de 2,5 mm en el segmento apicoposterior del lóbulo superior izquierdo, , sin variaciones respecto a examen previo. Persiste quiste de contenido aéreo de 10 mm de diámetro en el segmento basal posterior del lóbulo inferior derecho. Linfonodos mediastínicos paratraqueales y aorto-pulmonares de tamaño dentro de rangos normales. No se observa derrame pleural. Corazón de tamaño normal. Discreta dilatación del esófago.
IMPRESIÓN: Pequeño nódulo pulmonar izquierdo de naturaleza indeterminada, sin cambios respecto a examen previo Ateromatosis calcica aortica.